Hallazgos: Árbol tráqueo bronquial principal permeable. Opacidad focal en vidrio esmerilado de aproximadamente 16 mm en el segmento apical del lóbulo superior derecho y otra de 12 mm en el segmento ápico posterior del lóbulo superior izquierdo. Enfisema centro lobulillar en el segmento ápico posterior del lóbulo superior izquierdo. Pequeño nódulo pulmonar de 4 mm en el segmento medial en lóbulo medio, sin cambios. No han aparecido nuevos nódulos pulmonares. Banda atelectásica subsegmentaria en el segmento lingular inferior. Superficies pleurales sin alteraciones. Grandes vasos mediastínicos de calibre, trayecto conservado. Corazón de tamaño normal. No se observa derrame pericárdico. Linfonodos mediastínicos de tamaño normal. Esqueleto torácico sin lesiones óseas destructivas.
Impresión: Estabilidad en tamaño del pequeño nódulo pulmonar del lóbulo medio. Mínimo enfisema centro lobulillar. Pequeñas áreas focales de vidrio esmerilado en ambos lóbulos superiores, que pueden estar en el contexto de cuadro inflamatorio infeccioso.